Tomografía computada de tórax

Hallazgos:
Examen técnicamente adecuado, con buena opacificación de la arteria pulmonar y sus ramas. Defecto de llenado central en rama para el segmento apicoposterior del lóbulo superior izquierdo compatible con trombo. Tronco de la arteria pulmonar de 26 mm de diámetro. Cámaras cardiacas de tamaño conservado, con relación VD/VI < 1. Aorta de calibre normal. Algunas placas parietales calcificadas en aorta. No se observan linfonodos mediastínicos aumentados de tamaño. Superficies pleurales y pericardio sin alteraciones. Árbol traqueo-bronquial principal permeable. Tubo traqueal con extremo distal a 64 mm de la carina. Múltiples focos de vidrio esmerilado y de condensación bilaterales de predominio periférico y de segmentos inferiores. Esqueleto torácico sin lesiones. Cambios degenerativos en columna dorsal. Catéter venoso central periférico derecho con extremo distal en la vena yugular derecha. Sonda enteral con extremo distal en fondo gástrico. Disminución difusa de la densidad hepática compatible con esteatosis.

Impresión diagnóstica:
Tromboembolismo pulmonar segmentario izquierdo de aspecto agudo, sin signos de sobrecarga ventricular derecha. Hallazgos pulmonares altamente sugerentes de neumonía Covid 19. Catéter venoso central periférico derecho con extremo distal mal posicionado. Ateromatosis aórtica.